Informe de TC de tórax

Hallazgos:
Vía aérea central permeable. Pulmones sin imágenes de condensación ni nódulos sospechosos. Tenue retículo subpleural en el aspecto posterior de los lóbulos superiores y segmento superior del lóbulo inferior derecho, inespecífico y sin cambios. No se observa derrame pleural. Corazón de tamaño normal. Pericardio fino. Grandes vasos mediastínicos de trayecto y calibre conservados. No se observa linfonodos mediastínicos mayores de 10 mm. Nódulo tiroideo para ístmico izquierdo de 9 mm, sin cambios. Esqueleto torácico sin lesiones infiltrativas.

Impresión:
Estudio sin evidencia de diseminación torácica. Nódulo tiroideo izquierdo, sin cambios.